TC de tórax
Hallazgos: Vía aérea principal permeable. En particular, no se observa imagen nodular endotraqueal previamente descrita. Pequeñas bronquiectasias en el lóbulo inferior derecho, sin cambios. Densidades nodulares centrolobulillares en el lóbulo superior derecho, algunas de ellas con distribución en árbol en brote, asociadas a pequeño foco de condensación periférico en el segmento apical, que no estaba presente en estudio previo. Bandas atelectásicas en los lóbulos superiores y banda parenquimatosa en el lóbulo medio de aspecto residual. No se observa derrame pleural. Pequeños focos de engrosamiento pleural apicales bilaterales, a derecha de mayor tamaño que en examen previo. Grandes vasos mediastínicos de trayecto y calibre conservado, con placas de ateroma mixtas parietales aórticas, con superficie irregular en la aorta descendente. Corazón de tamaño normal. Calcificaciones en el anillo mitral. Linfonodos axilares bilaterales, supraclaviculares bilaterales, paratraqueales superiores e inferiores bilaterales, prevasculares, subaórticos, periesofágicos, paracardíacos derechos e hiliares derechos aumentados de tamaño hasta 13 mm en la región axilar izquierda, sin cambios significativos.
Impresión diagnóstica: Hallazgos compatibles con bronquiolitis infecciosa del lóbulo superior derecho. Adenopatías supraclaviculares, axilares, mediastínicas e hiliares sin cambios. Ateromatosis aórtica.